TC de tórax

Descripción de hallazgos:
Condensación mal delimitada que compromete principalmente el segmento apical del LSD, mide aproximadamente 60 mm de diámetro y está cavitada con presencia de niveles hidroaéreos en su interior. Impresiona amputar los bronquios adyacentes y determina significativa disminución de calibre de las estructuras vasculares. Está asociada a marcado engrosamiento bronquial de todo el lóbulo superior, a engrosamiento septal liso y escaso vidrio esmerilado. Se observa otros focos de condensación nodulares en los segmentos anterior del lóbulo superior derecho y en la periferia del lóbulo inferior izquierdo. Otros nódulos pulmonares bilaterales, de márgenes mal definidos, los de mayor tamaño en la língula, de 9 mm y en el segmento superior del lóbulo inferior derecho, este último cavitado, mide 15 mm. Enfisema centroacinar y paraseptal apical bilateral moderado. Leve a moderado derrame pleural bilateral, mayor a izquierda, que se encuentra loculado en el lóbulo inferior izquierdo. Corazón de tamaño normal. Pericardio sin alteraciones. Calcificaciones coronarias. Catéter venoso yugular derecho con extremo distal en vena cava inferior. Placa ateromatosa blanda escasamente calcificada, no ulcerada, en el origen de la subclavia izquierda que determina estenosis significativa de aproximadamente un 70 % del lumen. Pequeña adenopatía retrotraqueal de 8 mm, inespecífica. Esqueleto torácico sin lesiones infiltrativas evidentes. Secuelas traumáticas en los arcos costales 2º y 3º anteriores derechos. Aumento de densidad del tejido adiposo subcutáneo de la pared toracoabdominal, sugerente de edema.

Impresión diagnóstica:
Condensación parcial del lóbulo superior derecho. Dadas sus características, no es posible descartar lesión neoplásica subyacente. Indispensable controlar después de tratamiento. Focos de condensación en el lóbulo inferior izquierdo. Nódulos pulmonares bilaterales, algunos cavitados, de naturaleza indeterminada, pueden ser de origen infeccioso o neoplásico. Derrame pleural bilateral, loculado a izquierda. Moderado enfisema pulmonar bilateral. Ateromatosis coronaria. Placa ateromatosa que determina estenosis significativa en el origen de la subclavia izquierda.